Tomografía computada de tórax
Hallazgos: Árbol traqueo-bronquial principal permeable. No se observan imágenes de condensación ni nódulos sospechosos. Superficies pleurales y pericardio sin alteraciones. Corazón de tamaño normal. Grandes vasos mediastínicos de trayecto y calibre normales. Linfonodos mediastinicos aumentados de tamaño paratraqueales bilaterales y paraaórticos, el mayor de ellos de 15mm a nivel paratraqueal superior derecho. Esqueleto torácico sin lesiones traumáticas ni infiltrativas evidentes. Multiples linfonodos aumentados de tamaño a nivel supraclavicular y cervical inferior bilaterales.
Impresión: Adenopatías mediastínicos superiores, supraclaviculares y cervicales, que pueden corresponder a una enfermedad linfoproliferativa. Una etiología infecciosa parece menos probable. Indispensable estudio histológico.